Hallazgos: Vía aérea principal permeable. Engrosamiento difuso de las paredes bronquiales. Leve enfisema pulmonar paraseptal. Persiste atelectasia parcial del segmento lateral del lóbulo medio. Algunos nódulos pulmonares en el lóbulo superior derecho hasta 5 mm, sin variaciones. No se identifica nódulos de carácter sospechoso. Tenue patrón de atenuación en mosaico pulmonar bilateral. No se observa derrame pleural. Grandes vasos mediastínicos permeables y de calibre conservado. Extensas placas de ateroma parietales aórticas parcialmente calcificadas, con superficie irregular en la aorta descendente. También hay compromiso ateromatoso de origen de los troncos supraaórticos con disminución de calibre aproximadamente 50% de origen de AC común izquierda. Corazón de tamaño normal. Calcificaciones coronarias. No se observa derrame pericárdico. Algunos linfonodos mediastínicos e hiliares menores de 10 mm, algunos con calcificaciones. Esqueleto torácico sin lesiones infiltrativas.
Impresión: Leve enfisema pulmonar. Atelectasia parcial crónica del lóbulo medio. Algunos signos de enfermedad de la vía aérea pequeña. Ateromatosis aortocoronaria y de troncos supraaórticos, según lo descrito.